Hallazgos:
Adecuada opacificación de arteria pulmonar y de sus ramas no identificando defecto de llene sugerentes de trombos. Arteria pulmonar de calibre conservado, mide hasta 27 mm a nivel del tronco. Relación VD/VI menor a 1. Árbol tráqueo-bronquial principal permeable. Grandes vasos mediastínicos de trayecto y calibre normal. Ateromatosis calcica del cayado y aorta descendente. Pulmones bien insuflados, aumento del intersticio peribroncovascular axial y periférico asociado a engrosamiento septal. No se observa derrame pleural. Adenopatias pretraqueales y periesofágicas. Corazón de tamaño normal. Hernia hiatal.

Impresión:
Examen negativo para T.E.P. Hallazgos descritos compatibles con congestión pulmonar. Hernia hiatal. Adenopatias pretraqueales y periesofágicas.